Descripción de hallazgos:
Vía aérea principal permeable. Tubo traqueal a 35 mm de la carina. Leve disminución de tamaño de las atelectasias de los lóbulos inferiores. Prácticamente ha desaparecido el foco de vidrio esmerilado peribroncovascular de lóbulo superior derecho, mientras que el foco de relleno alveolar periférico de base en pleural del mismo lóbulo muestra discreta disminución de tamaño y en su evolución se ha comportado como un infarto pulmonar. Derrame pleural izquierdo leve, de similar cuantía. Grandes vasos del mediastino permeables y de calibre normal. Persisten los defectos de llene compatible con trombos en ramas segmentarias del lóbulo inferior derecho y se ha hecho evidente un defecto en rama subsegmentaria anterior del lóbulo superior derecho. Corazón de tamaño conservado. Catéter central derecho con extremo distal en aurícula derecha. Sonda enteral avanzada aabdomen. No se observa adenopatías mediastínicas. Esqueleto torácico sin lesiones destructivas.